Informe de TC de tórax
Antecedentes clínicos: VIH. Obs neumonía versus síndrome linfoproliferativo.
Hallazgos: Tráquea y bronquios permeables, de calibre normal. Leve engrosamiento bronquial bilateral. Opacidades en vidrio esmerilado bilateral difuso, más confluente y evidente en el lóbulo superior izquierdo. No se observan focos de condensación ni nódulos sospechosos. Superficies pleurales normales, sin derrame. Aorta torácica y arteria pulmonar de calibre conservado. Corazón de tamaño normal. Linfonodos mediastínicos levemente aumentados de tamaño. No se observan adenopatías hiliares. Leve aumento de tamaño linfonodos cervicales inferiores y axilares bilaterales. Estructura ósea sin lesiones.
Impresión: Foco de vidrio esmerilado bilateral mayor en el lóbulo superior izquierdo que en el contexto clínico impresiona corresponder a un compromiso infeccioso, posiblemente por germen oportunista. Linfonodos mediastínicos, cervicales inferiores y axilares levemente aumentados de tamaño.